Tomografía computada de tórax
Hallazgos: Vía aérea principal permeable. No se observa focos de condensación. Pequeño nódulo pulmonar de 3 mm en el segmento apical del lóbulo superior derecho, presente en examen previo. No se observa otros nódulos pulmonares. No se observa derrame pleural. Superficie pleural lisa. Grandes vasos del mediastino permeables y de calibre conservado. Corazón de tamaño normal. No se observa derrame pericárdico. Linfonodos mediastínicos de tamaño normal. Reservorio en hemitórax derecho, con catéter con extremo distal insinuado en aurícula derecha. Esqueleto torácico sin lesiones infiltrativas.
Impresión: Pequeño nódulo pulmonar de lóbulo superior derecho de naturaleza indeterminada.